Informe de TC de tórax

Antecedentes:
Control nódulo de 12 mm en el lóbulo superior izquierdo. Se compara con tomografía de marzo de 2017.

Hallazgos:
Tráquea y bronquios permeables. Leve dilatación bronquial en el lóbulo medio. No se observan focos de condensación. Persiste un nódulo subsólido de 12 mm en el lóbulo superior izquierdo, sin imágenes de componente sólido. En el resto del parénquima no se observan otros nódulos. Banda parenquimatosa de aspecto residual en la língula y lóbulo medio. Superficies pleurales normales, sin derrame. Aorta ascendente de diámetro límite normal superior (40 mm). Placas de calcio a la pared aórtica y el territorio coronario izquierdo. Arteria pulmonar de calibre conservado. Corazón de tamaño normal. No se observan adenopatías hiliares o mediastínicas. Estructura ósea sin lesiones destructivas o infiltrativas.

Impresión diagnóstica:
Nódulo subsólido en el lóbulo superior izquierdo sin cambios.